Descripción de hallazgos: Árbol traqueo-bronquial principal permeable. No se observa focos de condensación ni nódulos sospechosos. Resolución casi total de las opacidades parenquimatosas en vidrio esmerilado visualizadas en examen previo. Trazas de enfisema centrolobulillar y paraseptal bilateral. No se observa derrame pleural. Superficies pleurales y pericárdica sin alteraciones. Corazón de tamaño normal. Grandes vasos mediastínicos de trayecto y calibre conservados. El tronco de la arteria pulmonar mide 24mm. Placas de ateroma aórticos calcificados. No se observan adenopatías mediastínicas. Cambios degenerativos dorsales. Fractura costal antigua del arco lateral de la sexta costilla izquierda. Lesión nodular excéntrica en el arco lateral de la cuarta costilla derecha de 9 mm de bordes escleróticos, bien definidos, con un centro de densidad grasa, de aspecto no agresiva.
Impresión diagnóstica: Resolución casi total de las opacidades parenquimatosas en vidrio esmerilado visualizadas en examen previo. Trazas de enfisema centrolobulillar y paraseptal. Ateromatosis aórtica.